Tomografía computada de tórax
Descripción de hallazgos: Examen técnicamente suficiente, con opacificación de la arteria pulmonar y sus ramas. No se observa defectos de llene en el árbol arterial pulmonar compatibles con trombos. Tronco de la arteria pulmonar de 28 mm de diámetro. Cámaras cardiacas de tamaño conservado, con relación VD/VI < 1. Restantes vasos mediastínicos sin alteraciones. Árbol traqueo-bronquial principal permeable. Proceso expansivo del lóbulo inferior izquierdo, nódulo en el segmento basal anteromedial del mismo lóbulo y los restantes nódulos pulmonares izquierdos más pequeños, sin cambios significativos. Engrosamiento septal pulmonar izquierdo. Disminución significativa del derrame pleural izquierdo, actualmente leve a moderado, persistiendo lóculo paraespinal superior izquierdo. Algunas burbujas de aire en el ápice izquierdo, realce de las hojas pleurales y contenido hiperdenso pleural basal compatible con antecedente de pleurodesis. Moderada reexpansión de la atelectasia del lóbulo superior izquierdo. Enfisema pulmonar sin cambios. Corazón de tamaño normal, con reposicionamiento parcial a izquierda. Mínima cantidad de líquido pericárdico. Adenopatías mediastínicas e hiliares sin cambios. Catéter de quimioterapia con extremo distal en vena cava superior. No se observa lesiones óseas destructivas. Signos de daño hepático crónico asociado a hipertensión portal.
Impresión: Examen sin evidencia de tromboembolismo pulmonar. Disminución significativa del derrame pleural izquierdo y reexpansión del lóbulo superior izquierdo. Resto sin cambios significativos.